INFORME DE TC DE TÓRAX

DESCRIPCIÓN DE HALLAZGOS:
Arbol tráqueo bronquial principal permeable. No observo adenopatías mediastínicas. Corazón de tamaño normal. Aorta y ramas supra aórticas principales de calibre normal y permeables. Se observan algunas placas ateromatosas calcificadas en aorta y arterias coronarias. En el parénquima pulmonar se identifican áreas de enfisema centro acinar bilateral principalmente a nivel de los lóbulos superiores. Finas bandas atelectásicas a nivel lingular y en base izquierda. Nódulo sólido de 4 mm en el segmento apical del lóbulo superior derecho. Nódulo en vidrio esmerilado de 4 mm en el segmento apical del lóbulo superior derecho. Nódulo en vidrio esmerilado de 4 mm en el segmento posterior del lóbulo superior izquierdo. No observo derrame pleural ni neumotórax. Como hallazgo incidental se identifica lóbulo tiroídeo derecho con extensión intratorácica y un nódulo mixto de 10 mm de diámetro en su espesor.

IMPRESIÓN DIAGNÓSTICA:
Enfisema centro acinar bilateral. Nódulos pulmonares sólido y en vidrio esmerilado en los segmentos mencionados, de naturaleza indeterminada. Ateromatosis calcica de aorta y arterias coronarias. Bocio intratorácico con nódulo tiroídeo derecho.